Informe de TC de tórax
Hallazgos: Tráquea y bronquios principales permeables y de calibre normal. No se observan focos de condensación. Atelectasias basales bilaterales. Derrame pleural laminar bilateral. Corazón de tamaño normal. Leve derrame pericárdico. Grandes vasos mediastínicos de trayecto y calibre normales. Linfonodos mediastínicos prevasculares y retropectorales bilaterales y cervicales inferiores izquierdos de hasta 11 mm. Pequeño linfonodos en cadena mamaria interna izquierda de hasta 6 mm. Esqueleto torácico sin lesiones traumáticas ni infiltrativas evidentes. Espondilosis multisegmentaria. Sonda de alimentación enteral con extremo distal en antro gástrico. Glándula tiroides aumentada de tamaño, de parénquima heterogéneo.
Impresión diagnóstica: Derrame pleural laminar bilateral y leve derrame pericárdico. Pequeñas adenopatías mediastínicas y cervicales inferiores izquierdas, inespecíficas. Atelectasias bibasales. Bocio.